TC DE TÓRAX

DESCRIPCIÓN DE HALLAZGOS:
Moderado artefacto de movimiento respiratorio. Adecuada opacificación de la arteria pulmonar y sus ramas, sin observarse defectos de llenado. Tronco pulmonar mide 32 mm de diámetro mayor. Aorta de calibre normal, con placas de ateroma calcificadas. Corazón aumentado de tamaño, a expensas de cavidades derechas y aurícula izquierda. Calcificaciones coronarias. Pericardio fino. Marcapasos en región pectoral izquierda, tres electrodos cuyos extremos se localizan en aurícula y ventrículo derechos. Tráquea y bronquios principales permeables. Tapones mucosos de bronquios segmentarios en ambos lóbulos inferiores y en lóbulo medio. Atelectasia completa del lóbulo inferior derecho y del lóbulo medio, parcial del lóbulo inferior izquierdo y algunas bandas atelectásicas del lóbulo superior izquierdo. No se observan focos de condensación ni nódulos pulmonares sospechosos. Leve derrame pleural derecho. No se observan linfonodos aumentado de tamaño. Fracturas costales izquierdas con callo óseo de las 5ta y 6ta costilla y fracturas sin signos de consolidación de las costillas izquierdas 7ma, 8va y 9na. Secuelas de fractura de la 2da, 3era, 4ta y 8va costillas derechas. Ascenso del hemidiafragma derecho. Moderada cantidad de líquido peritoneal. Derrame pleural derecho y atelectasia pasiva del LID. En abdomen superior se aprecia signos de daño hepático crónico.

IMPRESIÓN:
Sin hallazgos de tromboembolismo pulmonar. Atelectasias bibasales, de mayor tamaño a derecha. Derrame pleural derecho. Dilatación de la arteria pulmonar. Cardiomegalia. Fracturas costales bilaterales, algunas de ellas de aspecto reciente y otras de aspecto secuelar. Daño hepático crónico.